Descripción de hallazgos:
Al comparar con tomografía del año 2008 ha disminuido levemente el compromiso reticular y algunas áreas de aumento de densidad en vidrio esmerilado visible en examen anterior. Las áreas de panalización y bronquiectasias por tracción visibles no presentan variación. No se observa progresión de las lesiones. No hay focos de condensación, signos de atrapamiento aéreo ni nódulos centrolobulillares. Granuloma calcificado en el pulmón derecho. Grandes vasos de configuración y calibre normal. Ateromatosis aórtica. Corazón de tamaño normal.

Impresión diagnóstica:
Control NSIP con leve disminución del compromiso pulmonar al comparar con estudios previos.